Tomografía computada de tórax

Descripción de hallazgos:
Árbol traqueobronquial principal permeable. Pequeño traqueocele posterolateral derecho. Pulmones adecuadamente insuflados. Lóbulo de la ácigos (variante anatómica). No se identifican nódulos pulmonares sospechosos. Superficies pleurales y pericardio sin alteraciones. Grandes vasos mediastínicos sin alteraciones. No se identifican adenopatías mediastínicas ni hiliares.

Impresión:
Examen sin evidencia de diseminación macroscópica intratorácica de tumor rectosigmoidea.